Informe de TC de tórax

Descripción de hallazgos:
Vía aérea principal permeable. Moderado enfisema centro - lobulillar y paraseptal. Opacidad nodular lobulada en el segmento apical del lóbulo superior derecho, de 17 x 12 x 19 mm de localización excéntrica sin invasión pleural evidente que capta medio de contraste EV. Tenue aumento de atenuación en vidrio esmerilado periférico a la lesión sólida descrita Engrosamiento del intersticio peribroncovascular evidente en los broncos segmentarios del lóbulo superior derecho y leve engrosamiento septal interlobulillar del segmento apical del lóbulo superior derecho. Opacidad lineal basal derecha y otra izquierda, probablemente atelectásicas o cicatriciales. No se observan focos de condensación. No se observa derrame ni engrosamientos pleurales. Corazón de tamaño normal. Aorta con leve dilatación en su porción descendente con diámetro de hasta 28 mm, y con placas calcificadas parietales. Restantes vasos mediastínicos permeables, de calibre normal. Adenopatías paratraqueales derechas e hiliares derechas que tienden a formar conglomerados de hasta 58 mm, heterogéneas con medio de contraste. Leve disminución del calibre vascular adyacente Adenopatía cervical inferior derecha de 35 mm, con importante efecto de masa sobre la vena yugular interna ipsilateral. Espondilosis dorsal. No se observan lesiones destructivas en el esqueleto torácico.

Impresión:
Lesión nodular apical derecha, sospechosa de una lesión neoplásica. Adenopatías mediastínicas y cervicales inferiores ipsilaterales de aspecto metastásico. Moderado enfisema centrolobulillar y paraseptal. Ateromatosis aórtica cálcica. Leve dilatación de aorta descendente.